TC de tórax

Descripción de hallazgos:
Árbol traqueo-bronquial principal permeable. No se observa imagen de condensación. Atelectasias de aspecto cicatricial asociado a bronquiectasias en el segmento posterior del lóbulo superior derecho y en el segmento apicoposterior de lóbulo superior izquierdo. Nódulos centrolobulillares y pequeñas opacidades en vidrio esmerilado agrupados en el segmento superior del lóbulo inferior derecho, que puede corresponder a bronquiolitis infecciosa. Nódulo periférico basal posterior del lóbulo inferior izquierdo de 7 mm. Con una calcificación central irregular, sugerente de hamartoma. Superficie pericárdica sin alteraciones. Grandes vasos mediastínicos de calibre y trayecto normales. Corazón tamaño normal. No se observan linfonodos mediastínicos ni hiliares aumentadas tamaño. Secuelas de fractura antigua de la sexta y séptima costillas izquierdas.

Impresión:
Cicatrices pulmonares de ambos lóbulos superiores. Foco de bronquiolitis del lóbulo inferior derecho. Nódulo de aspecto benigno en lóbulo inferior izquierdo.